INFORME DE TC DE TÓRAX
DESCRIPCIÓN DE HALLAZGOS: Vía aérea central permeables. Impactación mucosa en bronquios distales del lóbulo inferior derecho. Los focos de consolidación del lóbulo superior izquierdo y segmento superior del lóbulo inferior izquierdo han disminuido de tamaño, al igual que del lóbulo medio. Persiste condensación con broncograma aéreo del lóbulo inferior derecho, y atelectasia pasiva del lóbulo inferior izquierdo, sin variación significativa. Derrame pleural bilateral leve a moderado, con componente cisural a derecha sin variación significativa. No observo adenopatías mediastínicas. Placas de ateroma calcificado del arco aórtico, y troncos supraaórticos. Calcificación coronaria severa. Corazón de tamaño normal. Vía venosa central yugular izquierda con extremo distal en vena cava superior.
IMPRESIÓN: Disminución de tamaño de focos de consolidación bilaterales, sin observar nuevos focos. Ateromatosis aortocoronaria. Derrame pleural bilateral.